TOMOGRAFÍA COMPUTADA DE TÓRAX
ANTECEDENTES CLÍNICOS: Ca Testicular Con Recidiva retroperitoneal. Antecedente de LALA, Linfadenectomía mediastínica y Lobectomía pulmonar derecha. Estudio pre quirúrgico de nueva LALA y hernioplastia. No se cuenta con estudios previos.
DESCRIPCIÓN DE HALLAZGOS: Vía aérea central principal permeable. Artefacto de movimiento respiratorio que disminuye la calidad de imagen. En este contexto no identifico focos de condensación ni nódulos pulmonares mayores de 5 mm. Atelectasias basales izquierdas. Cambios postquirúrgicos de lobectomía inferior derecha y ascenso del hemidiafragma derecho. Corazón de tamaño normal. Superficies pleurales y pericardio sin alteraciones. Grandes vasos mediastínicos de calibre y trayecto conservado. Como variante de la arteria vertebral izquierda nace desde el arco aórtico. Lesión nodular con centro hipodenso localizada anterior a la arteria subclavia izquierda y que mide de 19 x 20 mm en sus ejes axiales. Pequeña adenopatía retrocrural derecha de 7 mm. Esqueleto torácico sin lesiones agresivas evidentes.
IMPRESIÓN DIAGNÓSTICA: Lobectomía inferior derecha. Lesión nodular en mediastino prevascular, que puede corresponder a una adenopatía de aspecto sospechoso. Pequeña adenopatía retrocrural derecha, indeterminada.